Hallazgos:
Árbol tráqueo-bronquial principal permeable. Grandes vasos mediastínicos de trayecto y calibre normal. Recesos pericárdicos prominentes. Pulmones bien insuflados, sin imágenes de condensación ni nódulos mayores a 3 mm. Opacidades en banda de aspecto atelectasico en lobulo inferior izquierdo. No se observa derrame pleural. No se observa linfonodos mediastínicos aumentados de tamaño. Corazón de tamaño normal. Cambios degenerativos de columna dorsal.

Impresión diagnóstica:
Examen sin evidencia de diseminación intratoracica. Atelectasias basales izquierdas.